INFORME DE TC DE TÓRAX
HALLAZGOS: Árbol tráqueo bronquial principal permeable. Grandes vasos mediastínicos de trayecto y calibre normal. Pulmones adecuadamente insuflados sin imágenes de condensación. Nódulo pulmonar sólido de 13 mm en el segmento anterior del lóbulo superior derecho. Nódulo pulmonar sólido de 7 mm en el segmento anterior del lóbulo inferior derecho. Nódulo pulmonar sólido de 6 mm en el segmento lingular. Nódulo pulmonar sólido de 3 mm en el segmento lateral del lóbulo inferior izquierdo. Nódulo subpleural de 3 mm en el segmento lateral del lóbulo inferior izquierdo. No se observan linfonodos mediastínicos aumentados de tamaño. No se observa derrame pleural ni neumotórax. Corazón de tamaño normal. No se observa derrame pericárdico.
IMPRESIÓN: Nódulos pulmonares compatibles con diseminación de enfermedad de base.